TC de tórax
Hallazgos: Árbol traqueobronquial principal permeable. HALLAZGOS: Árbol traqueobronquial principal permeable. No se identifican focos de condensación ni nódulos sospechosos. Bandas atelectásicas en el LID. No se observa derrame pleural ni neumotórax. Corazón de tamaño normal. Ateromatosis cálcica coronaria. No se observa derrame pericárdico Grandes vasos mediastínicos de calibre normal. El tronco de la arteria pulmonar mide 24 mm. Ateromatosis cálcica del arco aórtico, vasos supraaórticos y aorta descendente. Adenopatía hiliar derecha de 11 mm. No se observa linfonodos mediastinicos aumentados de tamaño. No se observan lesiones óseas de aspecto agresivo. Catéter venoso central derecho, con extremo distal en aurícula derecha. Cercano a la unión cavo-atrial presenta un defecto de llene pediculado sugerente de trombo adherido a su pared. Nódulos tiroideos.
Impresión: Imagen sugerente de trombo adherido en el extremo distal del catéter. Ateromatosis aortocoronaria y de vasos supraaórticos.